TC de tórax
Hallazgos: Tráquea y bronquios permeables. No se observan focos de condensación ni nódulos sospechosos. Granuloma calcificado en el pulmón izquierdo. Superficies pleurales normales sin engrosamientos o derrame. Aorta torácica de trayecto y calibre conservado. Placas de ateroma en la pared aórtica. Tronco de la arteria pulmonar de calibre normal. Corazón de tamaño normal. Persisten ganglios hiliares bilaterales aumentados de tamaño, sin cambios al comparar con estudio previo. También se observan ganglios mediastínicos levemente aumentados de tamaño, sin variaciones. Hernia hiatal por deslizamiento con gran parte del estómago en el tórax. Adenopatías axilares izquierdas la mayor de ellas de 21 mm, sin cambios al comparar con estudio anterior. Estructura ósea sin lesiones destructivas o infiltrativas.
Impresión: Adenopatías hiliares y axilares sin cambios al comparar con estudio previo. Hernia hiatal.